TOMOGRAFÍA COMPUTADA DE TÓRAX

HALLAZGOS:
Reservorio en región pectoral izquierda con catéter con extremo distal en vena cava superior. Árbol traqueo-bronquial principal permeable. No se observan imágenes de condensación ni nódulos sospechosos. Superficies pleurales y pericardio sin alteraciones. Corazón de tamaño normal. Grandes vasos mediastínicos de calibre y trayecto conservados. No se observan linfonodos mediastínicos aumentados de tamaño. Reservorio subcutáneo en la pared torácica superior izquierda con extremo de catéter en vena cava superior. Cambios degenerativos de columna dorsal. No se observan lesiones óseas destructivas ni infiltrativas.

IMPRESIÓN DIAGNÓSTICA:
No se demostró diseminación torácica.